Descripción de hallazgos:
Vía aérea principal permeable, con secreciones en el lumen de la tráquea. Dilataciones bronquiales cilíndricas en lóbulos inferiores. Menor volumen del pulmón izquierdo. Algunas bandas parenquimatosas atelectásicas en el segmento apical del lóbulo superior derecho y periféricas en la língula y lóbulos inferiores. Opacidad pleuroparenquimatosa pequeña de aspecto residual apicoposterior de lóbulo superior izquierdo. Pequeños nódulos calcificados bilaterales, benignos. Tenue patrón de atenuación en mosaico en el pulmón izquierdo, con leve menor calibre de los vasos en las áreas hipodensas. No se observa derrame pleural. Tiroides aumentada de tamaño, con nódulos bilaterales, destacando un nódulo de 16 mm en el aspecto inferior del lóbulo izquierdo. Grandes vasos mediastínicos permeables. Placas de ateroma calcificadas aórticas y en el origen de los troncos supraaórticos. Dilatación sacular de la aorta descendente supradiafragmática hasta 33 mm. Corazón de tamaño normal, no se observa derrame pericárdico. No se identificaron adenopatías. Sin lesiones óseas de carácter agresivo.

Impresión diagnóstica:
Bandas parenquimatosas de aspecto secuelar y algunas bronquiectasias bilaterales, de predominio a izquierda, con posible bronquiolitis constrictiva de pulmón izquierdo. Ateromatosis aórtica. Pequeño aneurisma de aorta descendente. Bocio nodular.